INFORME DE TC DE TÓRAX

HALLAZGOS:
Adquisición en espiración y con artefacto de movimiento respiratorio, lo que limita a la interpretación del examen. Vía aérea principal permeable. Traqueocele posterolateral derecho. Bronquiectasias quísticas y cilíndricas en la base del hemitórax izquierdo. Extensos focos de condensación y vidrio esmerilado asociado a engrosamiento septal y bronquial que comprometen ambos lóbulos Imagen aérea en el espesor del foco de condensación del lóbulo inferior izquierdo, que impresiona corresponder a un quiste respetado. Consolidación del segmento lateral y diminución de volumen del lóbulo medio posiblemente atelectásico, parece menos otro foco de condensación. Enfisema centrolobulillar y paraseptal leve. Derrame pleural bilateral leve, mayor a derecha, sin signos de loculación. Pericardio fino, sin derrame. Tronco de la arteria pulmonar aumentado de calibre, mide 39 mm. Aorta de calibre conservado con extensa ateromatosis calcificada. Ateromatosis de troncos supraaórticos, calcificaciones en planos valvulares aórtico y mitral y en arterias coronarias. Marcada elongación de vasos supraaórticos. Arteria bronquial dilatada (3 mm) que nace del arco aórtico y se dirige al hilio derecho. Cardiomegalia a expensas de cavidades derechas. Adenopatías paratraqueales inferiores derechas y subcarinales de hasta 16 mm. Adenopatías hiliares derechas parcialmente calcificadas de hasta 11 mm. Acuñamiento anterior de cuerpos vertebrales dorsales medios y lumbar superior.

IMPRESIÓN:
Focos de condensación y vidrio esmerilado multifocales de aspecto infeccioso/inflamatorio. Derrame pleural bilateral leve. Enfisema pulmonar leve. Adenopatías mediastínicas, posiblemente reactivas. Ateromatosis aortocoronaria y de vasos supraaórticos. Dilatación del tronco de la arteria pulmonar y crecimiento de cámaras cardíacas derechas, que puede estar en contexto de hipertensión pulmonar. Bronquiectasias cilíndricas y quísticas.